Tomografía computada de tórax
Hallazgos: Adecuada calcificación de la arteria pulmonar y de sus ramas principales, no identificando defectos de llene categóricos en el árbol arterial pulmonar sugerentes de tromboembolismo pulmonar. Algunas imágenes de menor opacificación de ramas subsegmentarias basales posteriores, que impresionan corresponder más probablemente a artefactos de flujo. Corazón aumentado globalmente de tamaño, con relación de las cámaras ventriculares VD / VI menor de 1. Pericardio fino, sin derrame. Ya no se observa derrame pleural izquierdo. Tronco de la arteria pulmonar 25 mm. Aorta torácica de calibre conservado. Placas ateromatosas en el arco aórtico y aorta descendente. Vía aérea central principal permeable. Cánula traqueal bien posicionada. Escasas secreciones bajo la cánula. Persistencia de las opacidades pulmonares bilaterales, las cuales al comparar con serie de estudios previos (por ejemplo del 6 de octubre de 2020) muestran disminución en densidad y extensión de los focos de condensación, siendo más significativo en bases pulmonares. Estos cambios son menos evidentes al comparar con estudio del 27 de octubre de 2020. La dilatación bronquial, la distorsión de la arquitectura pulmonar con disminución de volumen y las densidades reticulares de predominio periférico, se mantienen sin mayores cambios. Adenopatías paratraqueales inferiores y subcarinales de hasta 15 mm. Adenopatías hiliares de hasta 10mm, similares. Disminución de tamaño de la colección en relación al músculo esternocleidomastoideo derecho, actualmente mide 12 x 6mm. Sonda enteral con extremo distal infradiafragmático.
Impresión diagnóstica: Examen signos categóricos de tromboembolismo pulmonar. Control de neumonía covid 19, que muestra disminución de los focos de condensación pulmonares, con persistencia de los elementos de fibrosis y del menor volumen pulmonar. Resolución de derrame pleural izquierdo. Colección en músculo esternocleidomastoideo derecho de leve menor tamaño.